Descripción de hallazgos: Adecuada opacificación de la arteria pulmonar y sus ramas principales, con artefacto de latido cardiaco que limita la evaluación del examen. No se observan defectos de llene categóricos en el árbol arterial pulmonar que sugieran trombos. Tronco de la arteria pulmonar de 24 mm de diámetro, normal. Signos de crecimiento ventricular izquierdo, con relación VD/VI < 1. Calcificaciones coronarias y del plano valvular aortico. Aorta de calibre normal, elogada, con calcificaciones parietales. Linfonodos paratraqueales inferiores de hasta 10 mm, subcarinales de 14 mm Superficies pleurales y pericardio sin alteraciones. Árbol traqueo-bronquial principal permeable, de paredes engrosadas. Bronquioectasias y bronquiolectasias por tracción bilaterales. Opacidades en vidrio esmerilado parchadas, asociadas a condensaciones peribroncovasculares y perifericas multifocales en ambos campos pulmonares, con respecto subpleural en algunas áreas. Enfisema centorlobulillar, de predominio lóbulos superiores. Esqueleto torácico sin lesiones traumáticas ni infiltrativas evidentes. Imagen hipovascular de 7 mm en el segmento VI hepático.
Impresión: Examen sin evidencias de tromboembolismo pulmonar. Signos de crecimiento ventricular izquierdo, en este estudio no gatillado. Bronquioectasias y bronquiolectasias por tracción bilaterales, sugerente de enfermedad intersticial con elementos de fibrosis. Los hallazgos descritos hacen plantear el diagnostico diferencial de enfermedad infecciosa, neumonia organizada, neumonia, eosinófila crónica, entre otras. Enfisema centrolobulillar. Ateromatosis aorto-coronaria y calcificaciones del plano valvular aortico.